TC de tórax

Descripción de hallazgos:
Árbol tráqueo-bronquial principal permeable. Grandes vasos mediastínicos de trayecto y calibre normal. Pulmones bien insuflados, sin imágenes de condensación ni nódulos. No se observa derrame pleural. Adenopatías mediastínica paratraqueales superiores e inferiores de hasta 17 mm. Lesión solidoquistica prevascular, de aproximadamente 54 x 29 mm., en continuidad con el timo. Corazón de tamaño normal.

Impresión:
Lesión del mediastino anterior, plantea un quiste tímico o menos probable linfangioma. Adenopatias parataqueales.